Hallazgos:
Árbol traqueo-bronquial principal permeable. Pulmones adecuadamente insuflados, sin imágenes de condensación. Múltiples nódulos pulmonares calcificados, e imágenes de impactación mucosa bronquial. Nódulos de 2 y 4 mm en el segmento basal lateral y posterior del lóbulo inferior izquierdo (imágenes 137 y 163 respectivamente). Nódulo de 5 mm en el segmento basal posterior del lóbulo inferior derecho (imágen 214). No se identifica derrame pleural. Corazón de tamaño normal. Ateromatosis de arterias coronarias, no se observa derrame pericárdico. Grandes vasos mediastínicos de trayecto y calibre normales. Ateromatosis aórtica y de troncos supraaórticos. No se observan linfonodos mediastínicos aumentados de tamaño. Gruesa calcificación ganglionar en mediastino subcarinal. Fracturas antiguas del cuarto al séptimo arco costal posterior derecho. Cambios degenerativos de la columna dorsal. Calcificación del ligamento longitudinal anterior entre T3 y T7. Incidentalmente se identifican signos de nefropatía crónica bilateral, con imágenes nodulares exofíticas bilaterales de aspecto quístico.

Impresión:
Pequeños nódulos pulmonares bilaterales, de naturaleza indeterminada. Nódulos pulmonares calcificados y calcificación mediastínica compatibles con enfermedad granulomatosa antigua. Ateromatosis aórtica y de troncos supraaórticos. Leve calcificación de arterias coronarias.